Informe de TC de tórax
Hallazgos: Vía aérea principal permeable. No se observan focos de condensación. Quiste del espacio aéreo de 6 mm en el segmento superior del LID. Pequeñas opacidades nodulares en el LSD Nódulos sólidos de 4 y 5 mm en el segmento basal lateral del LII. No se aprecian otros nódulos mayores a 4 mm. No se observa derrame pleural. No se observa linfonodos mediastínicos aumentados de tamaño. Corazón de tamaño normal. Grandes vasos mediastínicos de trayecto y calibre normal.
Impresión: Nódulos sólidos de aspecto indeterminado.